Informe de TC de tórax

Hallazgos:
Arbol traqueobronquial principal permeable Grandes vasos mediastinicos de calibre y trayecto conservados No se observa derrame pleural ni signos de edema pulmonar. Ha desaparecido la opacidad focal del LM. Finas bandas atelectasicas en la base del LII Corazon de tamaño normal No se observa derrame pericardico Linfonodos mediastínicos de tamaño normal. Esqueleto torácico sin lesiones destructivas.

Impresión diagnóstica:
Sin hallazgos patológicos significativos.